Tomografía computada de tórax
Hallazgos: Sospecha de tromboembolismo pulmonar, se cuenta con tomografía del 12 de junio. Hallazgos. Artefacto por movimiento respiratorio en las bases, que disminuye la calidad de imagen. Adecuado contraste de la arteria pulmonar y sus ramas, no se observaron defectos de llenado compatibles con trombos en sus ramas principales. Tronco arterial pulmonar de calibre normal. Corazón de tamaño normal, no se observa derrame pericárdico. Aorta torácica permeable de calibre normal. No se identifical derrame pleural ni neumotórax. Algunos linfonodos subaórticos de hasta 11 mm. Vía aérea principal permeable. Mínima dilatación bronquial bibasal. Leve aumento de compromiso pulmonar bilateral, continua predominando el vidrio esmerilado y se han agregado algunas áreas de condensación periféricas en lóbulos inferiores y en el lóbulo superior derecho. Disminución de volumen de los lóbulos inferiores. No se observa lesiones óseas de carácter agresivo.
Impresión: Sin evidencias de tromboembolismo pulmonar. Leve aumento del compromiso pulmonar bilateral. Pequeñas adenopatías subaórticas.